HALLAZGOS:
Árbol traqueo-bronquial principal permeable. Pulmones sin imágenes de condensación. Nódulo ovalado subpleural en segmento basal lateral del LII de 4mm (imagen 248) sin cambios y nódulo triangular en cisura menor compatibles con linfonodos, sin cambios. No han aparecido otros nódulos pulmonares. Superficies pleurales y pericardio sin alteraciones. Corazón de tamaño normal. Grandes vasos mediastínicos de trayecto y calibre normales. Ateromatosis mixta aórtica. No se observan linfonodos mediastínicos ni axilares aumentados de tamaño. Esqueleto torácico sin lesiones infiltrativas ni traumáticas. Reservorio de quimioterapia en región pectoral derecha con extremo del catéter en unión cavo-atrial. Pequeñas calcificaciones mamarias bilaterales, sin variaciones. Tiroides aumentada de tamaño, con nódulos bilaterales, de mayor tamaño a izquierda. Pequeña hernia hiatal por deslizamiento.

IMPRESIÓN DIAGNÓSTICA:
Examen sin evidencias de diseminación torácica. Bocio nodular. Hernia hiatal. Ateromatosis aórtica.